TOMOGRAFÍA COMPUTADA DE TÓRAX
HALLAZGOS: Tráquea permeable, de calibre irregular, con disminución de calibre progresiva desde la glotis hacia caudal en una longitud de aproximadamente 6.5 cm, alcanzando un diámetro mínimo en tráquea subglótica de 6 mm en inspiración y que colapsa durante la espiración, en un punto ubicado a aproximadamente 6 cm de la carina. El segmento de menor diámetro compromete aproximadamente 2.5 cm de la longitud craneocaudal de la tráquea. Actualmente no se identifica la membrana luminal descrita previamente. Pequeños traqueoceles de las paredes laterales de la tráquea superior. Catéter venoso yugular izquierdo con tronco venoso braquiocefálico izquierdo. Bronquios fuentes permeables.
IMPRESIÓN DIAGNÓSTICA: Estenosis de tráquea subglótica con signos de traqueomalacia según lo descrito.